TOMOGRAFÍA COMPUTADA DE TÓRAX
HALLAZGOS: Se logra adecuado contraste a nivel de arteria pulmonar y sus ramas segmentarias. No se identifican defectos de llene endoluminales compatibles con trombos. Arteria pulmonar de calibre normal, mide hasta 26 mm de diámetro máximo. La relación ventrículo derecho - ventrículo izquierdo es menor a 1 y no se observa desviación del tabique interventricular hacia la izquierda. Aorta toráxica y troncos arteriales supra aórticos de calibre normal y permeables. Placas de ateroma calcificadas aórticas. Corazón de tamaño aumentado, sin derrame pericardico. Árbol tráqueo-bronquial principal de calibre normal y permeable. Pulmones bien insuflados. En el segmento lingular del lóbulo superior izquierdo se observa un foco de condensación con broncograma aéreo. En el segmento basal lateral del lóbulo inferior derecho se identifica un nódulo de 6 mm de naturaleza indeterminada. No hay derrame pleural ni neumotórax. No se observa linfonodos mediastínicos mayores a 10 mm. Suturas metálicas de esternotomía.
IMPRESIÓN DIAGNÓSTICA: Examen negativo para tromboembolismo pulmonar actual. Foco de condensación lingular izquierdo. Nódulo pulmonar derecho de naturaleza indeterminada.